Tomografía computada de tórax
Hallazgos: Tráquea y vía aérea central permeables. Pulmones distendidos, sin alteración intersticial. Nódulo de 4 mm. en segmento posterior del lóbulo superior derecho (imagen 135). No observo otros nódulos. No hay derrame pleural ni pericárdico. Corazón y vasos del mediastino de calibre y trayecto normales. No observo adenopatías mediastínicas hiliares ni supraclaviculares. Calcificación en tronco de arteria coronaria izquierda. Tiroides con una imagen nodular hipodensa en el lóbulo tiroídeo derecho, de aproximadamente 10 mm.
Impresión: Pequeño nódulo pulmonar de aspecto indeterminado. Ateromatosis coronaria. Nódulo tiroídeo.